Hallazgos:
Arbol traqueobronquial principal permeable. Parénquima pulmonar de densidad tomográfica conservada, volumen normal, no se observa signos de compromiso intersticial, masas ni nódulos pulmonares. En el mediastino no hay adenopatías, grandes vasos mediastínicos de calibre normal. Finas calcificaciones en el arco aórtico y en arterias coronarias. Corazón de tamaño normal. No hay alteraciones pericárdicas. Esófago torácico de caracteres tomográficos habituales. No observo derrame ni neumotórax. En forma incidental los cortes incluyen abdomen, demuestran una disminución difusa de la densidad del hígado.

Impresión:
Ateromatosis coronaria. Esteatosis hepática difusa.